Hallazgos:
Árbol traqueo-bronquial principal permeable. Tubo endotraqueal a 26 mm de la carina. Menor insuflación del pulmón derecho, con desviación ipsilateral del mediastino. Condensación - Atelectasia que compromete el lóbulo superior derecho, con algunas opacidades en vidrio esmerilado parcheado adyacentes. También se observan focos de vidrio esmerilado parchado en el los segmento superior del lóbulo inferior derecho y en los segmentos basales. No se observan nódulos sospechosos. No se aprecia derrame pleural ni pericárdico. Corazón aumentado de tamaño de forma global.. Grandes vasos mediastínicos de trayecto y calibre normales. No se observan linfonodos mediastínicos aumentados de tamaño. Esqueleto torácico sin lesiones traumáticas ni destructivas

Impresión diagnóstica:
Condensación - Atelectasia del lóbulo superior derecho, con algunas opacidades en vidrio esmerilado sugerentes de compromiso inflamatorio - Infeccioso Cardiomegalia global.